Descripción de hallazgos:
Tráquea y bronquios fuentes permeables. Ascenso del hemidiafragma izquierdo con aspecto de parálisis frénica. Atelectasia parcial en la región medial del lóbulo superior derecho de aspecto cicatricial y atelectasia pasiva basal izquierda. Areas de opacidad en vidrio esmerilado bilaterales de predominio en lóbulo inferior derecho, inespecíficas. No se observa derrame pleural ni neumotórax. Focos de engrosamiento pleural derechos, que en la serie radiológica demuestran un lento aumento de su tamaño, el mayor de ellos mide 17 mm, se ubica en relación al segmento posterior del LID. Grandes vasos mediastínicos de calibre conservado. Corazón de tamaño conservado. La aurícula izquierda se encuentra improntada por el esófago, que se observa con contenido líquido y gas. Linfonodos mediastínicos de tamaño normal. Alambres de cerclaje esternales continuos.

Impresión:
Focos de engrosamiento pleural a derecha que han aumentado levemente al comparar con estudios previos. Parálisis frénica izquierda.